TC de tórax

Hallazgos:
Árbol traqueo -bronquial principal permeable. Escasas secreciones traqueales. No se identifican imágenes de condensación ni nódulos pulmonares sospechosos. Opacidades pleuro apicales bilaterales, de aspecto cicatricial. Como hallazgo predominante persisten áreas de opacidad en vidrio esmerilado en ambos lóbulos inferiores y en menor cuantía en el lóbulo medio y segmento inferior de la língula. Existen algunas áreas de respeto, más evidentes en base pulmonar izquierda. Se asocia la presencia fino retículo de similar distribución y algunas bronquiolectasias por tracción en lóbulos inferiores. No se observan elementos de panalización. Comparativamente con examen previo impresiona existir discreto menor densidad del vidrio esmerilado. Pericardio sin alteraciones. No se observa derrame pleural. No se identifican adenopatías mediastínicas ni axilares. Grandes vasos mediastínicos de calibre y trayecto conservados. Corazón de tamaño normal. Esqueleto torácico sin lesiones de aspecto destructivo ni infiltrativo. Pequeña hernia hiatal por deslizamiento.

Impresión diagnóstica:
Signos de enfermedad pulmonar intersticial sin elementos de fibrosis, con patrón inconsistente para UIP. Pequeña hernia hiatal.